Informe de TC de tórax

Hallazgos:
Se logra adecuado contraste a nivel de arteria pulmonar y ramas segmentarias. Se observan defectos de llene en arterias segmentarias para ambos lóbulos inferiores. Arteria pulmonar a nivel de la bifurcación de calibre normal, mide 25 mm Cámaras cardiacas de tamaño normal, sin desviación de septo y con relación VD/VI igual a 1. Árbol tráqueo-bronquial principal permeable. Tubo traqueal bien posicionado. Grandes vasos mediastínicos de trayecto y calibre normal. Enfisema centrolobulillar y paraseptal en los lóbulos superiores. Atelectasia cicatricial completa del lóbulo medio. Derrame pleural leve a moderado asociado a atelectasia pasiva de segmentos basales posteriores. No se observa linfonodos mediastínicos aumentados de tamaño. Sonda enteral avanzada hasta estómago.

Impresión:
Compatible con tromboembolismo pulmonar segmentario con signos de sobrecarga derecha. Derrame pleural bilateral. Enfisema pulmonar. Las opacidades en vidrio esmerilado pueden estar en el contexto del TEP o compromiso inflamatorio-infeccioso